TC DE TÓRAX
DESCRIPCIÓN DE HALLAZGOS: Árbol tráqueo-bronquial principal permeable. No se observan imágenes de condensación. Nódulo de 6 mm en el segmento posterior del lóbulo superior derecho, de menor tamaño que en el estudio previo (antes medía 13 mm). Ya no son visibles los demás nódulos descritos previamente y en su lugar se aprecian algunas atelectasias subsegmentarias, probablemente residuales. Superficies pleurales y pericardio sin alteraciones. No se observa derrame pleural. Corazón de tamaño normal. Grandes vasos mediastínicos de trayecto y calibre normales. Ateromatosis cálcica aortocoronaria y en el origen de la arteria subclavia izquierda. Disminución de calibre de la vena braquiocefálica y de las venas subclavia y yugular derechas a nivel de su confluencia, con presencia de algunas colaterales, sin cambios significativos respecto al estudio previo. Vena yugular, subclavia y tronco venoso braquicefálico izquierdo de calibre conservado. Vena cava superior permeable y de calibre normal. Tenue aumento de densidad de las partes blandas axilares y torácicas derechas, menos marcados que en estudio previo, con algunos linfonodos axilares prominentes, de menor tamaño. No se observan linfonodos mediastínicos aumentados de tamaño. No se identifican lesiones de carácter agresivo en el esqueleto torácico. Fracturas antiguas costales bilaterales, sin cambios. Pequeña hernia hiatal, sin cambios.
IMPRESIÓN: Signos de trombosis crónica de las venas braquiocefálica, subclavia y yugular derechas, sin variaciones significativas, con disminución de los cambios inflamatorios de la pared torácica ipsilateral. Resolución de los nódulos pulmonares descritos en estudio previo, persistiendo sólo una opacidad nodular en el lóbulo superior derecho, de menor tamaño. Resto del examen sin cambios significativos.